TC de tórax

Hallazgos:
El timo se encuentra ubicado en su posición anatómica, siendo de densidad tomográfica conservada, sin embargo, se observa aumento relativo de su tamaño, presentando un espesor de 12 mm (valor normal hasta 7 mm). No se observa masas tímicas. No se observa adenopatías mediastínicas. Las estructuras vasculares del mediastino son de calibre y trayecto conservado. Corazón de tamaño normal. Árbol tráqueo-bronquial principal permeable. En el parénquima pulmonar no se observa focos de condensación ni signos de enfermedad pulmonar intersticial. No hay derrame pleural ni pericárdico.

Impresión:
Aumento de tamaño del timo, el cual mantiene demás características morfológicas conservadas ¿hiperplasia?